TC de tórax
Descripción de hallazgos: Tráquea y bronquios principales permeables. No se observan focos de condensación pulmonar. Similar tamaño y morfología del nódulo pulmonar con calcificación central del segmento lingular inferior (imagen 160). No han aparecido nódulos sospechosos. Superficie pleural y pericárdica sin alteraciones. Grandes vasos mediastínicos de trayecto calibre normal. Como variante anatómica se observa origen común de arteria braquiocefálica derecha y la arteria carótida común izquierda. No se observan linfonodos mediastínicos, hiliares aumentados de tamaño. Fractura del arco anterior de la sexta costilla derecha, con callo óseo. Hernia de Bochdalek a izquierda, sin cambios.
Impresión diagnóstica: Examen sin evidencias de diseminación torácica. Nódulo pulmonar con calcificación central, de aspecto benigno, sin cambios.